Hallazgos: Se logra adecuada opacificación de la arteria pulmonar, la que es de calibre normal a nivel de su tronco principal. Se identifican defectos de llene endoluminales hipodensos en la rama para el lóbulo superior del pulmón derecho. Vasos mediastínicos principales de configuración habitual. Algunos linfonodos mediastínicos de tamaño en limite normal. Árbol traqueo bronquial principal de calibre normal, permeable. Pulmones hipo insuflados. Atelectasias en los segmentos posteriores en forma bilateral. No hay evidencias de derrame pleural ni neumotórax. Corazón de tamaño normal, con relación de ventrículo derecho-ventrículo izquierdo menor a 1. No hay signos de derrame pericárdico. Incidentalmente se observa la presencia de una hernia hiatal con ascenso del fondo gástrico al tórax. Imágenes hipodensas en el lóbulo tiroideo derecho, de hasta 6mm.
Impresión: Tromboembolismo pulmonar en la rama para el lóbulo superior derecho, sin signos de sobrecarga ventricular derecha. Imagen hipodensa en la tiroides, que se sugiere estudiar dirigidamente con ultrasonido. Hernia hiatal.